INFORME DE TC DE TÓRAX

HALLAZGOS:
Se logra adecuado contraste a nivel de arteria pulmonar y ramas segmentarias. Se observan defectos de llene compatibles con trombos en tronco anterior y ramas segmentarias, rama principal para el lóbulo medio y rama para el segmento medial del LM, origen de rama interlobar derecha y rama basales segmentarias de LID. A izquierda se observa compromiso de la rama para el segmento superior de LII y un trombo lineal en ramas para segmentos basales del LII. Arteria pulmonar a nivel de la bifurcación de calibre levemente aumentado, mide 31 mm. Corazón globalmente aumentado de tamaño y una relación VD/VI menor de 1. El foco de condensación heterogéneo del lóbulo inferior derecho presenta significativo aumento de tamaño al igual que las áreas en vidrio esmerilado asociadas. Se han agregado otros focos de condensación en lóbulo medio, en el lóbulo superior derecho y en el lóbulo inferior izquierdo que corresponden a hemorragia o infarto pulmonar. Engrosamiento peribronquial, de los septos en interlobulillares y algunas opacidades centrales en vidrio esmerilado, sin cambios. Calcificaciones en plano valvular aórtico y mitral. Ateromatosis aórtica y coronaria.

IMPRESIÓN DIAGNÓSTICA:
Tromboembolismo pulmonar multisegmentario con leve aumento del calibre del tronco de la arteria pulmonar lo que sugiere sobrecarga de cavidades derechas. Focos de infartos o hemorragia pulmonares bilaterales de mayor extensión y número respecto a estudio previo. Signos de edema pulmonar, sin cambios. Leve derrame pleural derecho. Resto del estudio sin variaciones.